TC de tórax
Descripción de hallazgos: Vía aérea principal con algunas secreciones que se movilizan con la tos. Bronquiectasias cilíndricas en lóbulos inferiores y leve engrosamiento bronquial. Nódulo sólido de 4 mm en el segmento lateral del lóbulo medio. No se observa nódulos de carácter sospechoso. Superficies pleurales sin alteraciones. Leve dilatación auricular izquierda. Pericardio sin alteraciones. Grandes vasos mediastínicos de calibre y trayecto conservado. Pequeña adenopatía hiliar derecha de hasta 12 mm. Esqueleto torácico sin lesiones agresivas. Hernia hiatal por deslizamiento. Ginecomastia.
Impresión: Bronquiectasias bibasales. Adenopatía hiliar, inespecífica. Hernia hiatal por deslizamiento.